Tomografía computada de tórax

Hallazgos:
Examen técnicamente adecuado, con buena opacificación de la arteria pulmonar y sus ramas. No hay defectos de llene en las ramas principales ni lobares de la arteria pulmonar. Defectos de llenado casi completamente oclusivos de las ramas para los segmentos superior del LID y basal anterior y posterior del LID, finos defectos lineales no oclusivos en rama del segmento anterior del LSD y medial del LM. Tronco de la arteria pulmonar de 37 mm de diámetro. Relación VD/VI > 1, hipertrofia de la pared del VD, rectificación del septo interventricular. Corazón aumentado de tamaño, principalmente de cavidades derechas. Mínimo derrame pericárdico. Dilatación de vena cava inferior y venas hepáticas, con reflujo del contraste hacia estas últimas, probablemente por insuficiencia tricuspidea. Arteria vertebral izquierda emerge del cayado aórtico como variante anatómica. Calcificaciones parietales en el arco aórtico, origen de troncos supraaórticos, anillo valvular aórtico y coronarias. Arterias bronquiales visibles, prominente a derecha. No se identifica linfonodos mediastinicos aumentados de tamaño. Superficies pleurales sin alteraciones. Árbol traqueo-bronquial principal permeable. Pulmones adecuadamente insuflados, parenquima de atenuación no homogenea constituyendo patrón en mosaico difuso. Impactación mucosa del bronquio segmentario anterior del LSD, opacidades acinares de relleno alveolar y en vidrio esmerilado, probablemente de naturaleza inflamatoria-infecciosa. Hemangioma del cuerpo vertebral D9

Impresión:
Signos de hipertensión pulmonar, sobrecarga crónica del VD e insuficiencia tricuspidea. Hallazgos consistentes con TEP crónico, con material organizado en múltiples ramas segmentarias a derecha, no se demostró defectos centrales. Opacidad de relleno alveolar y tapón mucoso bronquial en el LSD, probablemente de naturaleza inflamatoria-infecciosa. Ateromatosis aortocoronaria.